INFORME DE TC DE TÓRAX

HALLAZGOS:
Árbol traqueo bronquial principal permeable. No se observan imágenes de condensación. Nódulo de 3 mm en el segmento superior del lóbulo inferior derecho (imagen 151), sin cambios respecto a estudio previo. Atelectasia subsegmentarias bibasales. Corazón de tamaño normal. Grandes vasos mediastínicos de calibre y trayecto conservado. Ateromatosis calcificada aorto coronaria. Catéter reservorio en región supraclavicular derecha, con extremo distal en vena cava superior. Superficies pleurales y pericardio sin alteraciones. No se observa derrame. No se observan linfonodos mediastínicos, axilares ni supraclaviculares aumentados de tamaño. No se observan lesiones óseas destructivas en esqueleto torácico.

IMPRESIÓN:
Pequeño nódulo pulmonar derecho, estable, de naturaleza indeterminada. Ateromatosis calcificada aorto coronaria.